Tomografía computada de tórax

Descripción de hallazgos:
Árbol tráqueo-bronquial principal permeable. Grandes vasos mediastínicos de trayecto y calibre normal. Pequeños nódulos pulmonares sin variaciones con respecto a examen previo. Opacidades reticulares asociado a bronquiectasias de tracción en segmentos basales posterior y superior derechos sin variacion. No se observa derrame pleural. No se observa linfonodos mediastínicos aumentados de tamaño. Calcificaciones parietales en el arco aortico. Corazón de tamaño normal. Espondilosis dorsal.

Impresión:
Nódulos pulmonares sin variacion con respecto a examen previo. Ateromatosis calcica aortica